Tomografía computada de tórax

Hallazgos:
Árbol traqueo bronquial principal permeable. Leve engrosamiento de bronquios segmentarios e impactaciones mucosas periféricas. Pulmones sin focos de condensación. No se observa nódulos pulmonares de aspecto sospechoso. Líneas subpleurales y atelectasias por tracción paravertebrales derechas en relación a signos de espondilosis. Enfisema paraseptal leve y trazas de enfisema centrilobulillar. No se observa derrame pleural. Sin derrame pericárdico. Corazón de tamaño normal. Grandes vasos mediastínicos son de trayecto y calibre conservado. Calcificaciones parietales en anillo aórtico, aorta ascendente, arco aórtico, aorta descendente y vasos supraaórticos. Calcificaciones coronarias. Linfonodo subaórtico de 11 mm, inespecífico. No se observa lesiones infiltrativas en esqueleto torácico. Imagen focal hepática hipodensa en el segmento VI, de aspecto quístico. Pequeña hernia diafragmática posterior con contenido adiposo.

Impresión diagnóstica:
Enfisema pulmonar. Ateromatosis aortocoronaria.